Informe de TC de tórax

Descripción de hallazgos:
Árbol traqueo-bronquial principal permeable. Secreciones traqueales. No se identifica imágenes de condensación. Engrosamientos pleuropulmonares apicales estables desde 2012. Nódulos pulmonares sin cambios significativos respecto a número y tamaño. No han aparecido nuevos nódulos. También persiste sin cambios el nódulo endoluminal de 10 mm en el bronquio subsegmentario anterior del lóbulo superior izquierdo con dilatación e impactación mucosa bronquial hacia distal. Enfisema centrolobulillar leve, sin cambios. No se observa derrame pleural. Corazón de tamaño normal. Extensas ateromatosis mixta de la aorta, troncos supraaórticos y coronarias, con algunas placas de aspecto vulnerable hipodensas en el arco y la aorta descendente proximal, sin cambios. Grandes vasos mediastínicos de trayecto y calibre normales. No se observa linfonodos mediastínicos aumentados de tamaño. Osteopenia difusa. Ha aumentado el acuñamiento del cuerpo vertebral de L1, con esclerosis del cuerpo y leve retropulsión del muro posterior, sin masa de partes blandas asociada.

Impresión:
Estabilidad de los nódulos pulmonares conocidos. Nódulo endobronquial y broncocele secundario del lóbulo superior izquierdo, sin cambios. Aumento de tamaño de la fractura por aplastamiento de L1. Resto del estudio sin nuevos hallazgos de relevancia para consignar.